TOMOGRAFÍA COMPUTADA DE TÓRAX
HALLAZGOS: Árbol traqueo-bronquial principal permeable. Leve dilatación bronquial de lóbulos inferiores. Fino retículo periférico de predominio basal, que no se modifica en prono. Nódulos pulmonares bilaterales, de distribución aleatoria y en distintos tamaños, los de mayor tamaño: sólido cavitado de 11 mm en segmento apical del LSD (imagen 110), sólido de 6 mm en el segmento apicoposterior del LSI (imagen 125) y sólido de 10 mm en el segmento basal posterior del LII (imagen 344). No se identifica imágenes de condensación. Superficies pleurales y pericardio sin alteraciones. Corazón de tamaño normal. Extensas calcificaciones en arterias coronarias. Grandes vasos mediastínicos de trayecto normal. Dilatación de raíz aórtica y aorta ascendente, mide 45 mm en la aorta ascendente tubular y 46 en la región sinusal. Calcificaciones parietales aórticas y en troncos supraaórticos. No se observa lesiones óseas traumáticas ni destructivas. Cambios degenerativos de la columna dorsal. No identifico adenopatías mediastínicas según criterio de tamaño. Nódulo tiroideo hipodenso izquierdo de 8 mm.
IMPRESIÓN: Nódulos pulmonares bilaterales compatibles con implantes secundarios. Dilatación de la raíz aórtica y aorta ascendente. Ateromatosis aortocoronaria. Signos de enfermedad pulmonar difusa leve, con patrón indeterminado. Pequeño nódulo tiroideo.